INFORME DE TC DE TÓRAX
HALLAZGOS: Árbol tráqueo bronquial principal permeable. Tubo endotraqueal con su extremo distal a 28 mm. de la carina. Secreciones obstruyendo algunos bronquios segmentarios. Focos de relleno alveolar en segmento ápico posterior izquierdo y língula similares a estudio previo. Han aparecido otros pequeños focos de relleno alveolar o en vidrio esmerilado periféricos, uno en el lóbulo superior izquierdo y otros dos en el pulmón derecho. Ha aumentado el derrame pleural, actualmente de moderada cuantía. Atelectasia completa de lóbulos inferiores izquierdo y regiones posteriores de los lóbulos superiores. Corazón y grandes vasos sin cambios. Trombo de la vena yugular interna derecha descrito previamente. No se observa linfonodos mediastínicos aumentados de tamaño. No se observan lesiones óseas.
IMPRESIÓN DIAGNÓSTICA: Aumento del derrame pleural bilateral, asociado a atelectasias de lóbulos inferiores y segmentos posteriores de los superiores. Pequeños focos de relleno alveolar periféricos de posible origen inflamatorio. Sus características no son específicas de una aspergilosis. Resto del estudio sin variaciones.